Informe de TC de tórax

Descripción de hallazgos:
Examen técnicamente adecuado, con buena opacificación de la arteria pulmonar y sus ramas. Se aprecia un pequeño defecto de llene en una rama segmentaria-subsegmentaria de la língula, compatible con un trombo agudo. Tronco de la arteria pulmonar mide 24 mm de diámetro. Cámaras cardiacas de tamaño conservado, con relación VD/VI < 1. Grandes vasos mediastínicos de trayecto y calibre normales. No se observan linfonodos mediastínicos aumentados de tamaño. Superficies pleurales y pericardio sin alteraciones. Árbol traqueo-bronquial principal permeable. Pulmones adecuadamente insuflados. Se mantienen los pequeños y escasos focos de vidrio esmerilado de predominio periférico en lóbulo inferior derecho, medio y língula, sin cambios significativos. Persisten las opacidades lineales en ambos lóbulos inferiores de aspecto hipoventilatorio y las atelectasias subsegmentarias bibasales, sin cambios. No han aparecido focos de condensación, nódulos, derrame pleural ni neumotórax. Esqueleto torácico sin lesiones traumáticas ni infiltrativas evidentes.

Impresión:
Tromboembolismo pulmonar agudo en una rama segmentaria-subsegmentaria de la língula, sin signos sobrecarga ventricular. Pequeños focos de vidrio esmerilado sugerentes de neumonía covid19, sin cambios significativos. Resto del estudio no ofrece nuevos hallazgos relevantes que consignar.